Informe de TC de tórax

Hallazgos:
Enfisema pulmonar, depresión. Hallazgos. Vía aérea principal permeable, con algunas secreciones en la tráquea y bronquios principales. Engrosamiento parietal bronquial difuso. Moderado enfisema pulmonar centrolobulillar y paraseptal leve. No se observa focos de condensación ni nódulos de carácter sospechoso, tampoco derrame pleural. Grandes vasos mediastínicos de calibre normal. Calcificaciones parietales aórticas y en troncos supraaórticos. Corazón de tamaño normal. Calcificaciones en arterias coronarias. No se observa derrame pericárdico. Linfonodos mediastínicos menores de 10 mm, algunos calcificados. Pequeñas hernias diafragmática anterior y de la línea media supraumbilical con contenido adiposo. Secuela de fractura del tercer arco costal anterior derecho y de arcos costales posteriores inferiores bilaterales. Sin lesiones óseas de carácter agresivo. Nódulo hipodenso renal derecho cortical superior de aspecto quístico.

Impresión:
Enfisema pulmonar. Ateromatosis coronaria.